Hallazgos:
Árbol traqueobronquial principal permeable. Opacidades reticulares y panalización subpleurales con gradiente ápico-basal asociado a bronquiectasias y bronquiolectasias por tracción. Además presenta áreas de vidrio esmerilado asociada a zonas de fibrosis. En comparación con el estudio previo, ha aumentado el componente de fibrosis en extensión y con aparición de áreas de panalización. No se observa focos de condensación. Nó se observa nódulos pulmonares de aspecto sospechoso. Nódulo pulmonar calcificado de hasta 4 mm en lóbulo superior derecho. No se identifica derrame ni engrosamientos pleurales. El tronco de la arteria pulmonar encuentra dilatado, mide 39 mm. Aorta torácica de calibre normal. calcificaciones parietales aórticas, vasos supraaórticos y coronarias. Aumento de tamaño de cavidades cardíacas derechas. No se identifica derrame pericárdica. No se observan linfonodos mediastínico aumentados de tamaño. No se observan lesiones óseas de aspecto agresivo. Cambio degenerativo de columna dorsal. Lesión calcificada de 9 mm en el bazo, sin cambios

Impresión:
Enfermedad pulmonar difusa con aumento de los elementos de fibrosis, compatible con UIP. Dilatación del tronco arteria pulmonar y aumento de cavidades cardíacas derechas. Ateromatosis aortica y coronaria.